TOMOGRAFÍA COMPUTADA DE TÓRAX
HALLAZGOS: Examen técnicamente adecuado, con buena opacificación de la arteria pulmonar y sus ramas. No se observan defectos de llene en el árbol arterial pulmonar principal compatibles con trombos. Tronco de la arteria pulmonar de 26 mm de diámetro. Cardiomegalia a expensas de cavidades auriculares. Relación VD/VI < 1. Grandes vasos mediastínicos de trayecto y calibre normal. Ateromatosis cálcica de la aorta y mixta del origen de la arteria subclavia izquierda que determina una estenosis cercana al 30%. Reflujo del medio de contraste a venas hepáticas, sugerente de insuficiencia cardíaca. No se observan linfonodos mediastínicos aumentados de tamaño. Superficies pleurales y pericardio sin alteraciones. Árbol traqueo-bronquial principal permeable. Pulmones adecuadamente insuflados, sin imágenes de condensación. Esqueleto torácico sin lesiones traumáticas ni infiltrativas evidentes. Hernia de Bochdalek a izquierda con contenido adiposo.
IMPRESIÓN DIAGNÓSTICA: Examen sin evidencias de tromboembolismo pulmonar. Cardiomegalia a expensas de cavidades auriculares. Reflujo del medio de contraste a venas hepáticas, sugerente de insuficiencia cardíaca. Ateromatosis aórtica y de vasos supraaórticos.